TC de tórax

Descripción de hallazgos:
El examen presenta artefacto de movimiento respiratorio. Tráquea y bronquios principal derecho permeable. Invasión del bronquio lobar inferior izquierdo por masa sólida hiliar y mediastínica izquierda, que determina atelectasia completa del LS. Esta masa invade el pericardio, contacta ampliamente el arco aórtico, el tronco arteria pulmonar e invade de rama principal izquierda, además, impresiona invadir la orejuela izquierda. Leve derrame pericardico asociado. La masa además se extiende a la pared torácica anterior izquierda hasta alcanzar el plano muscular pectoral y destruyendo el cuarto arco costal anterior. Han aparecido algunos nódulos sólidos pulmonares derechos (Imágenes 104, 105, 107, 132, 222), el mayor de 10 mm en el segmento basal posterior y del lóbulo inferior. Además se aprecia al menos 2 masas hiliares derechas de mayor tamaño que en examen previo, la mayor de 23 mm. Derrame pleural laminar izquierdo. Corazón de tamaño conservado. Extensas calcificaciones en el anillo mitral y en el plano valvular aórtico. Grandes vasos mediastínicos de trayecto y calibre normales. Ateromatosis de arterias coronarias y extensa ateromatosis cálcica de la aorta. Pequeña hernia hiatal por deslizamiento. Adenopatías paracardíacas izquierdas de hasta 9 mm. De engrosamiento nodular suprarrenal izquierdo. Lesión de aspecto quístico pararrenal izquierdo de 48 mm, parcialmente visualizada.

Impresión:
Progresión de la enfermedad neoplásica descrita en estudio previo, con mayor extensión local pulmonar, mediastinica, de pared torácica izquierda y en pulmón derecho, según lo descrito. Ateromatosis aorto-coronaria. Hernia hiatal. Leve derrame pericárdico y leve derrame pleural izquierdo.